Tomografía computada de tórax
Hallazgos: Árbol traqueo-bronquial principal permeable. Pulmones con opacidades pulmonares en vidrio esmerilado y condensaciones parcheadas, bilaterales y difusas con predominio subpleural y en los lóbulos inferiores que comprometen todo los lóbulos pulmonares de predominio en los segmentos inferiores y subpleurales. Nódulo pulmonar sólido de 5 mm de diámetro en el segmento lateral del lóbulo medio (imagen 197 sería 1). No se identifican otros nódulos pulmonares mayores 5 mm de diámetro. No se identifica derrame pleural. Pericardio sin alteraciones. Corazón de tamaño normal. Grandes vasos mediastínicos de trayecto y calibre normales. Leve ateromatosis calcificada aórtico-coronario. Linfonodo paratraqueal inferior izquierdo aumentado de tamaño de hasta 14 mm de diámetro. No se observan otros linfonodos mediastínicos aumentados de tamaño. Esqueleto torácico sin lesiones traumáticas ni infiltrativas evidentes. Porción visible de la abdomen se visualizan lesiones focales hepáticas redondeadas, hipodensas ( promedio 5 UH), al menos cuatro la más grande de ellas de 37 mm de diámetro en el lóbulo hepático derecho. Hígado con disminución de su densidad forma difusa, sugerente esteatosis hepática.
Impresión: Hallazgos altamente sugerentes de neumonía por CoVID 19. Nódulo pulmonar sólido en el lóbulo medio, indeterminado. Ateromatosis calcificada leve aorto-coronaria. Adenopatía paratraqueal inferior izquierda. Lesiones hipodensas hepáticas que sugiere estudiar dirigidamente con estudio contrastado. Esteatosis hepática.